TC de tórax

Antecedentes clínicos:
Romboencefalitis en estudio, sospecha de paraneoplásico.

Hallazgos:
Adquisición en espiración. Vía aérea principal permeable, con algunas secreciones en el lumen de la tráquea. Atelectasia parcial de los lóbulos inferiores. No se observa focos de condensación ni nódulos pulmonares de carácter sospechoso. Pequeño nódulo pulmonar sólido de 5 mm en el segmento anterior del lóbulo superior derecho (imagen 144), inespecífico. No se observa derrame pleural. Grandes vasos mediastínicos permeables y de calibre conservado. Corazón de tamaño normal. No se observa derrame pericárdico. No se identifica adenopatías. Sonda enteral avanzada a estómago. No se observa lesiones óseas destructivas.

Impresión:
Sin hallazgos significativos.